Tomografía computada de tórax
Hallazgos: Examen técnicamente adecuado, con buena opacificación de la arteria pulmonar y sus ramas. Defecto de llene sugerente de trombo cabalgante en la bifurcaciñon del tronco de la arteria pulmonar, que se extiende a la rama para el segmento anterior del LSD, rama para el lóbulo medio y ramas segmentarias basales del LID. A izquierda existe compromiso de las ramas para los segmentos basales antero-medial y lateral. Tronco de la arteria pulmonar de 27 mm de diámetro. Cámaras cardiacas de tamaño conservado, con relación VD/VI < 1. Resto de grandes vasos mediastínicos sin alteraciones. No se observan linfonodos mediastínicos aumentados de tamaño. No se observa derrame pleural. Derrame pericardico laminar. Árbol traqueo-bronquial principal permeable. No se observan sin imágenes de condensación. Atelectasias bi basales. Esqueleto torácico sin lesiones traumáticas ni infiltrativas evidentes.
Impresión: Signos de tromboembolismo pulmonar bilateral sin sobrecarga ventricular derecha. Derrrame pericárdico laminar.